TC DE TÓRAX
HALLAZGOS: Se compara con TAC previo del 2008. Nódulo de 5 mm. de diámetro en el segmento medial del lóbulo medio no visible en examen previo. Nódulo en el lóbulo superior derecho inmediatamente posterior a un bronquio subsegmentario anterior. Mide 8 mm. de diámetro (medía 5 mm. ). Nódulo periférico de 4 mm. en el segmento basal posterior del lóbulo inferior derecho prácticamente imperceptible en examen previo Nódulo de 6 mm. en el segmento basal antero medial del lóbulo inferior izquierdo también casi imperceptible en examen previo. Nódulo de 4 mm. de diámetro en el segmento basal antero medial del lóbulo inferior izquierdo no visible en TAC previo. Nódulo de 2 mm. de diámetro en el segmento anterior del lóbulo superior izquierdo, no visible en TAC previo. Pequeño nódulo parcialmente calcificado en el segmento ápico posterior del lóbulo superior izquierdo sin cambios con respecto a TAC previo. El árbol traqueo bronquial principal se observa permeable. Las estructuras vasculares y mediastínicas no presentan alteraciones, salgo algunas placas calcificadas en las paredes aórticas. Variante anatómica con emergencia de la arteria carótida primitiva izquierda desde el tronco arterial braquiocefálico derecho. No se observa linfonodos mediastínicos aumentados de tamaño. Cámaras cardíacas de tamaño normal. No se observa derrame pericárdico.
IMPRESIÓN: Nódulos pulmonares bilaterales compatibles con metástasis, algunos nuevos y otros que han aumentado de tamaño con respecto a examen previo.